Hallazgos: Pulmones adecuadamente insuflados. Foco de condensación sin broncograma aéreo en el lobulo inferior derecho, comprometiendo parcialmente el segmento basal posterior y basal medial. Contacta la superficie pleural, sin evidencias de compromiso de la pared torácica. No se observa linfonodos mediastínicos mayores de 10 mm en el eje menor. No se observa derrame pleural ni neumotórax. Cámaras cardíacas de tamaño normal.